Descripción de hallazgos: Examen técnicamente adecuado, con buena opacificación de la arteria pulmonar y sus ramas. No se observan defectos de llene en el árbol arterial pulmonar compatibles con trombos. Tronco de la arteria pulmonar de 25 mm de diámetro. Cámaras cardiacas de tamaño conservado, con relación VD/VI < 1. Ateromatosis coronaria. Grandes vasos mediastínicos sin alteraciones. No se observan linfonodos mediastínicos aumentados de tamaño. Superficies pleurales y pericardio sin alteraciones. Árbol traqueo-bronquial principal permeable. Focos de condensación de distribución predominantemente periférica, que comprometen todos los lóbulos pulmonares más acentuados hacia las bases. Bandas parenquimatosas subpleurales bibasales. Espondilosis dorsal. Esqueleto torácico sin lesiones traumáticas ni de aspecto agresivo. Nódulos tiroideos bilaterales, el de mayor tamaño ubicado a izquierda mide 10 mm.
Impresión diagnóstica: Examen sin evidencias de tromboembolismo pulmonar. Hallazgos sugerentes de neumonía por COVID-19. Ateromatosis coronaria. Espondilosis dorsal. Nódulos tiroideos bilaterales.